INFORME DE TC DE TÓRAX
DESCRIPCIÓN DE HALLAZGOS: Tráquea y bronquios principales permeables. Tubo traqueal bien situado. Condensación de segmentos posteriores de ambos lóbulos inferiores, relativamente simétricos. No se observa derrame pleural. Grandes vasos de configuración y calibre conservado. Vía venosa con extremo en vena innominada la izquierda y en vena cava superior la derecha. Corazón de tamaño normal. No se observan linfonodos hiliares o mediastínicos aumentados de tamaño. Glándulas suprarrenales normales. En los cortes abdominales destaca alteración de la estructura del polo superior del riñón derecho, que se visualiza sólo parcialmente en este estudio.
IMPRESIÓN: Condensación en ambos lóbulos inferiores. Con este método no es posible definir si corresponde a condensación atelectásica o neumónica.